Informe de TC de tórax
Descripción de hallazgos: Traquea y bronquios principales permeables. Aorta, tronco de arteria pulmonar y vasos supraaórticos de calibre conservado y permeables. Calcificaciones parietales en arco aortico. Cavidades cardiacas sin alteraciones Parénquima pulmonar de densidad conservada. Fenómenos hipoventilatorios en ambas bases No se observan focos de condensación Pequeña colección liquido paraesofágica distal derecha. No se observa neumomediastino ni desviación de las estructuras vasculares Nódulos tiroideos bilaterales
Impresión: Liquida paraesofágica distal . Nodulos tiroideos bilaterales Fenómenos hipoventilatorios bibasales